Tomografía computada de tórax
Hallazgos: Árbol traqueo-bronquial principal permeable. Pulmones adecuadamente insuflados, sin imágenes de condensación ni nódulos sospechosos. Superficies pleurales y pericardio sin alteraciones. Corazón de tamaño normal. Grandes vasos mediastínicos de trayecto y calibre normales. No se observan linfonodos mediastínicos aumentados de tamaño. Hemangiomas en cuerpos vertebrales desde T5 a T7. Leve espondilosis dorsal, sin lesiones líticas evidentes. Nódulo tiroideo derecho de 8 mm, sin cambios significativos.
Impresión: Examen sin evidencias de diseminación intratorácica de su patología de base. Estudio sin cambios respecto a examen previo.